Informe de TC de tórax
Descripción de hallazgos: Examen limitado por artefacto de movimiento. Árbol traqueo-bronquial principal permeable. Similar extensión y distribución de los focos de condensación bilaterales, con menor componente de vidrio esmerilado. Resolución del engrosamiento septal liso bilateral y del derrame pleural laminar derecho. No hay derrame pleural izquierdo. Corazón de tamaño normal con calcificaciones en el anillo mitral. Superficie pericárdica sin alteraciones. Menor tamaño de las adenopatías axilares izquierdas. No han aparecido linfonodos mediastínicos mayores de 10 mm. Catéter venoso central subclavio izquierdo con extremo distal en vena cava superior. Se ha instalado sonda con extremo distal en cuerpo gástrico. Resto sin cambios.